Informe de TC de tórax

Hallazgos:
Vía aérea principal permeable. No se observa focos de condensación ni nódulos pulmonares mayores de 4 mm. Pequeños nódulos pulmonares mal definidos centrolobulillares periféricos en lóbulo superior izquierdo, posiblemente en relación con hábito tabáquico. Mínimo enfisema paraseptal en lóbulos superiores. No se observa derrame pleural. Grandes vasos mediastínicos permeables y de calibre conservado, con extensas placas de ateroma de predominio hipodenso parietales aórticas. Corazón de tamaño normal. No se observa derrame pericárdico. Linfonodos mediastínicos de tamaño normal. Hernia hiatal por deslizamiento. Esqueleto torácico sin lesiones destructivas.

Impresión:
Sin evidencias de diseminación secundaria. Mínimo enfisema pulmonar. Ateromatosis aórtica. Hernia hiatal.